Informe de TC de tórax

Descripción de hallazgos:
Vía aérea principal permeable. No se observan imágenes de condensación. En la actualidad, no se identifican los pequeños nódulos pulmonares descritos previamente en el lóbulo inferior izquierdo. No se observa derrame pleural ni neumotórax. Grandes vasos mediastínicos permeables y de calibre normal. Corazón de tamaño normal. Linfonodos mediastínicos de tamaño normal.

Impresión diagnóstica:
Desaparición de nódulos pulmonares izquierdos descritos en examen previo. Resto del estudio sin variaciones.